Informe de TC de tórax

Hallazgos:
Examen limitado por artefacto de movimiento respiratorio del paciente. Tubo traqueal bien situado. Sonda enteral con su extremo en el estómago. Catéter venoso subclavio izquierdo con su extremo en vena cava superior. Tráquea y bronquios principales permeables. Condensación y atelectasia posterior bilateral, que compromete completamente los lóbulos inferiores y en menor magnitud los superiores y lóbulo medio, asociado a leve derrame pleural bilateral. Engrosamiento septal leve y opacidades en vidrio esmerilado parcheadas bilaterales inespecíficas. Corazón severamente dilatado, con mayor diámetro de las 4 cámaras. Válvula mitral protésica. Pericardio sin alteraciones. Dilatación del tronco de la arteria pulmonar, mide 35 mm. Aorta de calibre conservado, con placas de ateromas calcificadas. Linfonodos para-aórticos y para-traqueales inferiores derechos aumentados de tamaño, miden hasta 10 mm. Hígado aumentado de tamaño, superficies lisas y aparente hipertrofia del lóbulo caudado, aumento de calibre de la vena cava inferior y venas hepáticas. Lesión hipodensa en el tercio superior del riñón derecho, de borde parcialmente calcificado, que mide 68 mm. Leve cantidad de líquido libre peritoneal. Osteopenia difusa. Cifosis dorso-lumbar . No se identifican lesiones óseas destructivas.

Impresión diagnóstica:
Atelectasia y condensación bilateral, mayor en los lóbulos inferiores. Leve derrame pleural bilateral. Cardiomegalia global. Signos sugerentes de hipertensión pulmonar. Hallazgos compatibles con hepatopatía y ascitis, posiblemente por congestión.